TC de tórax

Hallazgos:
Grandes vasos mediastínicos de trayecto y calibre normal, permeables. Corazón de tamaño en límite normal máximo. Adenopatías paratraqueales, subcarinales, prevasculares, en ventana aortopulmonar e hiliares bilaterales, algunas confluentes formando masas de hasta 4,6 cm a nivel subcarinal. Se observan también adenopatías axilares bilaterales de hasta 3,1 cm de diámetro mayor. Árbol tráqueo-bronquial principal permeable. No se observan focos de condensación ni masas pulmonares. Tenues imágenes en vidrio esmerilado lineales basales que impresionan hipoventilatorios. No se observa derrame pericardico. Leve cantidad de derrame pleural, a ambos lados.

Impresión:
Adenopatías mediastínicas, hiliares y axilares, considerar entre los diagnósticos síndrome linfoproliferativo. Derrame pleural.